TC de tórax
Hallazgos: Se logra adecuado contraste a nivel de arteria pulmonar y ramas segmentarias. No se observan defectos de llene sugerentes de trombos. Arteria pulmonar a nivel de la bifurcación mide 30 mm. Cámaras cardiacas de tamaño normal, sin desviación de septo y con relación VD/VI menor a 1. Derrame pericárdico de moderada cuantía. Arco aórtico a derecha. Neumonectomía derecha. No se observan imagines de condensación a izquierda Espacio post-neumonectomía derecho ocupado por líquido y gas (en comparación con examen previo, ha disminuido la cantidad de gas). No se observa linfonodos mediastínicos aumentados de tamaño. Tiroides aumentada de tamaño, con una imagen nodular hipodensa de 12 mm en el lóbulo izquierdo.
Impresión diagnóstica: Examen negativo para tromboembolismo pulmonar. Derrame pericardico. Neumonectomía derecha. Bocio nodular. Arco aórtico derecho.